Hallazgos:
Árbol tráqueo-bronquial principal permeable. Grandes vasos mediastínicos de trayecto y calibre normal. Pulmones bien insuflados, sin imágenes de condensación. Nódulo de 5 mm ubicado en segmento anteromedial del lóbulo inferior izquierdo. No se observa derrame pleural ni neumotórax. Linfonodos mediastínicos de características normales. Corazón de tamaño normal. Incidentalmente a nivel abdominal se observan signos de hepatectomía derecha y dos lesiones focales en segmentos hepáticos remanentes. Catéter de quimioterapia en región pectoral izquierda, con extremo distal ubicado en vena cava superior.

Impresión:
Nódulo pulmonar izquierdo que no estaba presente en estudio previo.